Tomografía computada de tórax

Descripción de hallazgos:
Examen técnicamente adecuado, con buena opacificación de la arteria pulmonar y sus ramas. Defecto de llene en la rama bronquial para el segmento superior del lóbulo inferior derecho compatible con trombo. Tronco de la arteria pulmonar de 30 mm de diámetro, en el límite alto de la normalidad. Corazón aumentado de tamaño, con relación VD/VI < 1. No se observa derrame pericárdico Ateromatosis calcificada aortocoronaria y en el origen de los vasos supraaórticos. No se observan linfonodos mediastínicos aumentados de tamaño. Derrame pleural bilateral leve, mayor a derecha. Tráquea y bronquios principales permeables, con leve engrosamiento parietal bronquial hasta el nivel segmentario. Opacidades nodulares, parcialmente confluentes, conformando focos de condensación parchados en segmentos apical y posterior del lóbulo superior derecho y en casi total extensión del lóbulo inferior izquierdo, en este último se asociada a vidrio esmerilado. Discreto patrón mosaico en lóbulo inferior derecho, con presencia de pequeñas opacidades centrolobulillares periféricas. En particular no se identifican imágenes de infarto. Leve aumento de tamaño de linfonodos mediastínicos a nivel paratraqueal derecho y subcarinal, posiblemente reactivos, menores a 10 mm en su eje menor. Cambio degenerativo de la columna dorsal.

Impresión:
Tromboembolismo pulmonar segmentario superior del lóbulo inferior derecho, sin signos de sobrecarga de cavidades derechas. Focos de condensación parchados en ambos campos pulmonares, de posible origen infeccioso. Derrame pleural bilateral leve. Cardiomegalia. Ateromatosis aortocoronaria y de vasos supraaórticos.